Tomografía computada de tórax

Hallazgos:
Árbol tráqueo-bronquial permeable con secreciones endoluminales. Cambios fibróticos pulmonares sin cambios. No se observan focos de condensación. Nódulo sólido con calcificación en el aspecto anterior de la língula, sin cambios. No se observa derrame pleural ni neumotórax. Superficie pericárdica sin alteraciones. Corazón de tamaño normal, con aumento de tamaño del ventrículo derecho. Grandes vasos mediastínicos de trayecto conservado. En el arco aórtico se identifica dilatación aneurismática hacia su porción ínfero-lateral izquierda, descrita en examen previo, sin cambios, sin signos de complicación. Calcificaciones parietales en el arco aórtico y aorta descendente, válvula aórtica y coronarias. No se identifican adenopatías mediastínicas. Hernia hiatal por deslizamiento. Secuela de fractura en el arco anterior de la quinta costilla derecha. Cambios degenerativos en la columna dorsal.

Impresión diagnóstica:
Examen sin cambios significativos respecto a estudio previo.